Informe de TC de tórax

Hallazgos:
Árbol traqueo-bronquial principal permeables. Pulmones de estructura normal, sin imágenes de condensación ni nódulos sospechosos. Superficies pleurales y pericardio sin alteraciones. Corazón de tamaño normal. Grandes vasos mediastínicos de trayecto y calibre normales. No se observan linfonodos mediastínicos aumentados de tamaño. Esqueleto torácico sin lesiones. Pequeñas hernias diafragmáticas posteriores con contenido adiposo sin signos de complicacion.

Impresión:
Examen sin hallazgos sugerentes de enfermedad inflamatoria o neoplásica en el tórax. Pequeñas hernias diafragmáticas posteriores no complicadas.